INFORME DE TC DE TÓRAX

HALLAZGOS:
Árbol traqueobronquial principal permeable. Focos de condensación de predominio periférico en todos los lóbulos derechos y LII, en los que se observa leve dilatación bronquiolar. No se observan nódulos de aspecto sospechoso. Superficies pleurales y pericardio sin alteraciones. Corazón de tamaño normal. Grandes vasos mediastínicos de calibre conservado. No se observan linfonodos mediastínicos aumentados de tamaño. Esqueleto torácico sin lesiones de aspecto agresivo. Fractura del arco anterior de la sexta costilla izquierda, con signos de consolidación parcial.

IMPRESIÓN DIAGNÓSTICA:
Neumonía multifocal, con hallazgos altamente sugerentes de COVID-19. Fractura del arco anterior de la sexta costilla izquierda, con signos de consolidación parcial.